Informe de TC de tórax
Hallazgos: Vía aérea principal permeable. No se observa condensaciones ni nódulos pulmonares sospechosos. Leve derrame pleural derecho. No se observa neumotórax. Grandes vasos del mediastino permeables y de calibre normal. Corazón de tamaño normal, sin derrame pericárdico. No se observa adenopatías mediastínicas, hiliares ni axilares. Esqueleto torácico sin lesiones destructivas.
Impresión: Leve derrame pleural derecho.